Descripción de hallazgos:
Árbol traqueo-bronquial principal permeable, con algunas impactaciones mucosas en la vía aérea distal. Engrosamiento difuso de las paredes bronquiales. Leve dilatación bronquial y bronquiolar en lóbulos superiores. Áreas de vidrio esmerilado de predominio en lóbulos superiores y distribución peribroncovascular, asociado a engrosamiento septal bilateral y pequeños focos de relleno alveolar en el lóbulo superior izquierdo. Nódulo de 5 mm en el segmento lateral del lóbulo medio. Mínimo enfisema centrolobulillar. Leve derrame pleural a derecha y laminar a izquierda. Corazón de tamaño normal. Pericardio sin alteraciones. Grandes vasos mediastínicos de trayecto y calibre normales. No se observa adenopatías mediastínicas ni hiliares. Esqueleto torácico sin lesiones traumáticas ni infiltrativas.

Impresión:
Opacidades en vidrio esmerilado bilaterales, probablemente en contexto de hemorragia alveolar en resolución. Pequeño nódulo pulmonar en el lóbulo medio, de naturaleza indeterminada. Leve derrame pleural derecho y laminar izquierdo.